TC de tórax
Descripción de hallazgos: Tráquea y bronquios principales permeables. Estructuras vasculares mediastínicas de trayecto y calibre normales. Discreta cambios ateromatosos en aorta descendente. No se observa linfonodos mediastínicos aumentados de tamaño. Corazón de tamaño normal. Pericardio fino. No se identifican nódulos pulmonares sospechosos mayores de 5 mm. Imagen aislada de enfisema centrolobulillar en el segmento superior del lóbulo inferior izquierdo. Moderada dilatación del esófago. Cambios postquirúrgicos de by-pass gástrico.
Impresión: Trazas de enfisema centrolobulillar. Ateromatosis aórtica leve.